Hallazgos: Examen técnicamente adecuado, con buena opacificación de la arteria pulmonar y sus ramas. No se observan defectos de llene en las ramas de la arteria pulmonar compatibles con trombos. Severa dilatación de la aurícula derecha e izquierda. Calcificaciones en el plano valvular mitral y en válvula aórtica. Calcificaciones en vasos coronarios. Pequeña cantidad de líquido pericárdico. Moderado derrame pleural izquierdo, con atelectasia lobar inferior izquierda y parcial de la língula. Leve a moderado derrame pleural derecho con atelectasia casi total lobar inferior derecha. Atelectasias subsegmentarias en lóbulo medio. Grandes vasos mediastínicos de trayecto conservado. Ateromatosis calcificada aórtica y de vasos supraaórticos. Dilatación del tronco de la arteria pulmonar, mide 32 mm de diámetro. No se observan linfonodos mediastínicos aumentados de tamaño. Numerosas adenopatías cervicales bajas bilaterales. Tráquea y bronquios principales permeables. No se observa imágenes de condensación ni nódulos sospechosos. Secuelas de fracturas antiguas del 3°,4° y 5° arco costal anterior derecho. No se identifican lesiones óseas de aspecto agresivo. Marcapasos en región pectoral izquierda, con cable continuo y electrodo en región apical del ventrículo derecho. Tubo de drenaje con extremo distal paraaórtico izquierdo en relación colección con burbujas de gas, adyacente a la anastomosis esófago-yeyunal.
Impresión: Dilatación del tronco de la arteria pulmonar. Severa dilatación biauricular. Derrame pleural bilateral, moderado izquierdo y leve - moderado derecho, asociado a atelectasias de ambos lóbulos inferiores y parcial de la língula. Colección hidroaérea adyacente a anastomosis esofagoyeyunal. Ateromatosis aortocoronaria y de vasos supraaórticos.